TC de tórax
Hallazgos: Aorta torácica de trayecto conservado, permeable. Se observa leve dilatación del segmento sinusal de la aorta ascendente, que mide 42 mm. Resto de los segmentos de aorta torácica de calibre normal. La aorta torácica presenta las siguientes medidas en sus segmentos. Anillo valvular aórtico: 34 mm Porción sinusal: 42 mm. Unión sinotubular: 32 mm. Aorta ascendente: 30 mm. Arco aórtico: 23 mm. Istmo: 21 mm. Aorta descendente : 21 mm. La válvula aórtica presenta fusión de las valvas derecha e izquierda, con cierre y coaptación incompleta durante la diástole (área de regurgitación de 0,5 cm2 Valva anterior de la mitral de mayor longitud, mide 36 mm. El tronco de la arteria pulmonar mide 24 mm. Corazón de tamaño normal. Pericárdico sin alteraciones. No se observa linfonodos mediastínicos aumentados de tamaño. Tráquea y bronquios principales permeables. No se identifican nódulos ni condensación pulmonar. Superficies pleurales lisas. No se identifican lesiones óseas destructivas.
Impresión diagnóstica: Dilatación del segmento sinusal de la aorta ascendente. Válvula aórtica bicúspide. Insuficiencia aórtica severa.